Informe de TC de tórax
Descripción de hallazgos: Árbol tráqueo-bronquial principal permeable. Atelectasias subsegmentarias bibasales. No se observa focos de condensación. No se observa nódulos pulmonares mayores a 4 mm. No identifico derrame pleural. Corazón de tamaño normal. Pericardio sin alteraciones. Grandes vasos mediastínicos de trayecto y calibre conservado. No se observa linfonodos mediastínicos aumentados de tamaño. En particular, los linfonodos paracardíacos derechos han disminuido de tamaño, midiendo actualmente 4 mm versus 9 y 11 mm. La lesión del 7° arco costal anterior derecho, ha disminuido significativamente de tamaño, identificándose un escaso componente de partes blandas y esclerosis del hueso remanente. No se identifica otras lesiones traumáticas ni destructivas en el esqueleto óseo torácico.
Impresión diagnóstica: Resolución de adenopatías paracardíacas derechas y significativa disminución de tamaño de la lesión costal derecha.